HALLAZGOS:
Aorta torácica permeable, sin flap de disección, úlcera penetrante ni hematoma intramural, elongada y tortuosa, con segmento en disposición horizontal que cruza hacia la derecha a la altura de T10. Presenta dilatación focal en el istmo de 45 x 46 mm y en el segmento descendente supradiafragmático una dilatación fusiforme con diámetro máximo de 45 x 44 mm, que se continua con una endoprótesis abdominal suprarrenal, ambas dilataciones algo mayores que en estudio previo. Extensa ateromatosis de la aorta torácica, con placas calcificadas y no calcificadas, con extensión a vasos supraaórticos, determinando estenosis de aproximadamente un 50% en la arteria carótida común izquierda. Tronco de la arteria pulmonar mide 27 mm, permeable. Sistema venoso central presenta disminución de calibre de las venas braquiocefálicas, así como de la porción distal de la vena cava superior y no se obtiene contraste en las venas yugulares internas; las venas axilar y subclavia derechas sólo tienen el calibre del catéter central y la vena subclavia izquierda se contrasta sólo en el segmento proximal, pero no hacia distal, tampoco la vena axilar ipsilateral. Las venas cava superior proximal y cava inferior están permeables y de calibre normal. Algunas colaterales venosas mediastínicas y en pared torácica. Catéter venoso doble lumen subclavio derecho con extremo en vena cava superior y catéter venoso de inserción periférica derecho con extremo en vena braquiocefálica derecha. Corazón con dilatación del VI y calcificaciones coronarias. Stents en arteria DA. Pericardio fino. Extenso aumento de volumen espontáneamente denso del plano muscular de la pared torácica anterolateral izquierda y de la mama izquierda, con algunas burbujas de gas en su espesor. También hay algunas burbujas de gas en el brazo proximal derecho, en los músculos rectos del abdomen y neumoperitoneo, posiblemente en contexto post operatorio. Tráquea y bronquios principales permeables. Tubo endotraqueal a 44 mm de la carina. Leve engrosamiento bronquial difuso bilateral, calcificación endobronquial apical derecha y algunas impactaciones mucosas en la vía aérea distal del lóbulo medio. Discreto engrosamiento septal liso pulmonar bilateral, puede reflejar edema intersticial. No se observan focos de condensación ni nódulos sospechosos. Derrame pleural bilateral de leve cuantía. Atelectasias parciales de los lóbulos inferiores. No se observan linfonodos aumentados de tamaño. Esqueleto tóracico sin lesiones traumáticas ni destructivas. Calcificaciones mamarias bilaterales. Tiroides aumentada de tamaño. Sonda enteral avanzada a abdomen.

IMPRESIÓN DIAGNÓSTICA:
Aneurismas del istmo aórtico y de aorta descendente supradiafragmática, de mayor tamaño que en estudio previo, sin signos de rotura inminente. Gran hematoma profundo de la pared torácica y mamario a izquierda, sin signos de sangrado activo. Ateromatosis aortocoronaria y de vasos supraaórticos, con estenosis significativa de la carótida común izquierda. Signos de trombosis venosa crónica axilo- subclavia derecha, yugular interna y braquiocefálica bilateral, según lo descrito y posible trombosis venosa reciente subclavia distal y axilar izquierda. Derrame pleural bilateral leve. Bocio difuso. Cardiomegalia.